TC de tórax
Hallazgos: Árbol traqueo bronquial principal permeable. No se observa condensación. Atelectasias subsegmentarias de ambos lóbulos inferiores. Mínimo enfisema centrolobulillar de lóbulos superiores. Nódulos de lóbulo inferior izquierdo (Imagen 68), lóbulo medio (Imagen 85) y lóbulo inferior derecho (Imagen 103), sin cambios significativos al comparar con estudio del año 2014. Vena cava izquierda persistente que llega al seno coronario y pequeña vena braquiocefálica izquierda, como variantes anatómicas. Aorta ascendente con leve aumento de calibre, con un diámetro de 37 mm. Arteria pulmonar de calibre aumentado, presenta un diámetro de 32 mm. Origen de la arteria carótida común izquierda se originan desde tronco braquiocefálico derecho. Corazón de tamaño conservado. No se observan linfonodos mediastínicos aumentados de tamaño. Superficie pleural y pericárdica sin alteraciones. Nódulo parcialmente calcificado de 3 mm, en lóbulo tiroideo izquierdo, sin cambios respecto a examen previo. Espondilosis de columna dorsal.
Impresión diagnóstica: Nódulos pulmonares estables. Signos de hipertensión pulmonar. Nódulo tiroideo sin cambios respecto a examen previo.